DESCRIPCIÓN DE HALLAZGOS:
Árbol traqueo-bronquial principal permeable. Pulmones sin imágenes de condensación ni nódulos sospechosos. En segmentos posteriores de ambos lóbulos inferiores se observan algunas atelectasias lineales, mayores a derecha. Superficies pleurales y pericardio sin alteraciones. Pequeña hernia de Bochdalek bilateral, sin signos de complicación. Corazón de tamaño normal. Grandes vasos mediastínicos de trayecto y calibre normales. Aorta torácica descendente de calibre del límite normal, mide 30 mm y presenta escasas calcificaciones parietales. Algunas calcificaciones en troncos supraaórticos. No se observan linfonodos mediastínicos aumentados de tamaño. Esqueleto torácico sin lesiones traumáticas ni infiltrativas evidentes. Secuela de fracturas costal derecha. Nódulo suprarrenal izquierdo de 14 mm, con densidad menor a 10 UH, que puede corresponder a un adenoma suprarrenal.

IMPRESIÓN DIAGNÓSTICA:
Ateromatosis aórtica y de troncos supraaórticos. Nódulo suprarrenal izquierdo, con las características de un adenoma.